TOMOGRAFÍA COMPUTADA DE TÓRAX

HALLAZGOS:
Tráquea y bronquios permeables. Moderado derrame pleural derecho, sin signos de loculación. No se observan evidentes engrosamientos nodulares de la pleura. Condensación en gran parte del lóbulo inferior derecho con respeto del segmento superior. En el hemitórax izquierdo no se observan alteraciones. Ascenso del hemidiafragma izquierdo secundario a las lesiones quísticas hepáticas. Grandes vasos de configuración y calibre conservado. Calcificaciones parietales aórticas. Corazón de tamaño normal. Leve a moderado derrame pericárdico. Enfisema subcutáneo que se distribuye principalmente en la región mamaria derecha.

IMPRESIÓN:
Moderado derrame pleural derecho. Condensación en el lóbulo inferior derecho. Enfisema subcutáneo. Derrame pericárdico.